Tomografía computada de tórax

Descripción de hallazgos:
Vía aérea principal permeable. No se observa focos de condensación ni nódulos pulmonares sospechosos. Pequeños nódulos cisurales derechos de hasta 4 mm, presentes en examen previo, sin cambios. No se observa derrame pleural. Grandes vasos mediastínicos de calibre conservado, con calcificaciones parietales aórticas y en troncos supraaórticos. Corazón de tamaño normal. Calcificaciones coronarias. Algunos linfonodos mediastínicos de hasta 11 mm. Linfonodos axilares derechos aumentados de tamaño, hasta 23 mm en la región retromamaria. Linfonodos submaxilares de hasta 14 mm. No se visualiza el lóbulo tiroideo derecho, en lóbulo izquierdo se encuentra aumentada de tamaño, presenta algunos nódulos hipodensos. Han aparecido varios nódulos sólidos en el plano adiposo subcutáneo de la pared torácica y abdominal anterior de hasta 7 mm, así como en el tejido adiposo de peritoneal del epigastrio. Esqueleto torácico sin lesiones destructivas.

Impresión diagnóstica:
Nódulos subcutáneos toracoabdominales de naturaleza determinada, no presentes en examen previo. Adenopatías axilares derechas. Linfonodos mediastínicos levemente aumentados de tamaño, sin cambios significativos. Ateromatosis aortocoronaria y de troncos supraaórticos. Nódulos tiroideos izquierdos.